Tomografía computada de tórax
Antecedentes: Nódulos pulmonares desde 2010. Ca tiroides T4 Nx Mx diagnosticado en 2013, sin control regular. Control nódulos pulmonares. Se dispone de estudio de Diciembre de 2013.
Descripción de hallazgos: Árbol tráqueo-bronquial principal permeable. Múltiples nódulos pulmonares sólidos de distribución irregular y diverso tamaño en todos los lóbulos pulmonares que ha aumentado de tamaño al comparar con estudio anterior. El mayor de 24 mm está en el segmento basal posterior izquierdo, rodeado por opacidad en vidrio esmerilado. El nódulo de mayor tamaño (estudio previo) en el mismo segmento ha aumentado de tamaño. A derecha nódulo mayor tamaño mide 15 mm (imagen 214). No se observan focos de condensación. Superficies pleurales y pericardio sin alteraciones. Corazón de tamaño normal. Grandes vasos mediastínicos de trayecto y calibre normales. Placas ateromatosas aisladas en arco aórtico. No se observa adenopatías mediastínicas. Esqueleto torácico sin lesiones traumáticas ni infiltrativas evidentes. Clips quirúrgicos en hígado. No se observa vesícula biliar.
Impresión diagnóstica: Nódulos pulmonares han aumentado en tamaño y cantidad respecto a estudio previo, compatibles con localización secundaria.